TC de tórax

Hallazgos:
Examen limitado por artefacto de movimiento. Aorta torácica de calibre normal, presentando calcificación moderada del arco aórtico. Corazón aumentado tamaño. Dilatación del tronco y arteria pulmonar. Sonda enteral por esófago torácico con extremo distal dirigido hacia el abdomen. Derrame pleural bilateral de leve cuantía asocia a atelectasia pasiva compresiva de la región posterior de ambos campos pulmonares. Parénquima pulmonar escasamente insuflado, presentando atelectasia subsegmentaria de predominio basal. Edema generalizado de las partes blandas de la pared y el tejido adiposo del mediastino.

Impresión diagnóstica:
El estudio con limitaciones técnicas, derrame pleural leve bilateral y atelectasia pasiva pulmonar asociada. Ateromatosis de la aorta torácica. Cardiomegalia. Signos de hipertensión pulmonar. Vía venosa yugular derecha con extremo en unión cavo atrial.